Informe de TC de tórax

Hallazgos:
Árbol traqueobronquial principal permeable. Han aumentado de tamaño algunos de los nódulos pulmonares que se controlan, a modo ejemplo: dos del segmento medial del LM actualmente miden 7 mm (previo 5 mm) (imagen 201) y 6 mm (previo 4 mm)(imagen 181), en el segmento lateral del LM de 5 mm (previo 3 mm) (imagen 165), otro en el segmento posterior del LSD mide 5 mm (previo 3 mm) (imagen 82), y en el segmento basal posterior del LID de 7 mm (previo 5 mm) (imagen 152). El resto de los nódulos no han aumentado significativamente de tamaño. Han aparecido dos nódulo en el segmento medial del lóbulo medio de 4 mm (imágenes 216 y 221) y otro de 3 mm en el segmento anteromedial del LII (imagen 278). Leve engrosamiento pleuroparenquimatoso apical y en el aspecto posterior de ambos lóbulos superiores, asociado a tenue retículo y a algunas bronquielectasias en segmento apical del LSD, sin cambios. Moderado enfisema paraseptal con bulas de hasta 33 mm, sin cambios. No se observan focos de condensación. Superficies pleurales sin alteraciones. Corazón de tamaño normal. Pericardio fino. Grandes vasos mediastínicos de trayecto y calibre normal. Leve ateromatosis aórtica parcialmente calcificada. No se observan linfonodos mediastínicos, hiliares ni axilares aumentados de tamaño. Tiroides de tamaño normal con nódulos hipodensos a derecha de hasta 12 mm sin cambios. Reservorio de quimioterapia en el espesor del celular subcutáneo de la región pectoral derecha con extremo distal del catéter en unión cavo-atrial. Esqueleto torácico sin lesiones de aspecto agresivo.

Impresión:
Progresión en tamaño y número de los nódulos pulmonares metastásicos bilaterales. Resto sin cambios significativos que consignar.